Tomografía computada de tórax

Hallazgos:
Árbol tráqueo-bronquial principal permeable. Grandes vasos mediastínicos de trayecto y calibre normal. Imágenes de enfisema centroacinar comprometiendo fundamentalmente los lóbulos superiores. Pequeños nódulos pulmonares menores de 4 mm de diámetro, sin variaciones con respecto a examen previo. Densidades lineales de aspecto residual en el lobulo medio y segmento anterior del lobulo superior derecho, asociadas a bronquiectasias cilíndricas. En los lóbulos inferiores también se observa algunas bronquiectasias cilíndricas, particularmente en los segmentos superiores, algunas con impactación mucosa. No se observa derrame pleural. No se observa linfonodos mediastínicos aumentados de tamaño. Corazón de tamaño normal.

Impresión diagnóstica:
Enfisema pulmonar. Bronquiectasias cilíndricas . Pequeños nódulos pulmonares bilaterales de naturaleza indeterminada, estables en tamaño.